Informe de TC de tórax

Hallazgos:
Condensación atelectásica de ambos lóbulos inferiores y língula. Moderado derrame pleural bilateral. Persiste nódulo pulmonar sólido, de bordes espiculados, con broncograma aéreo en el segmento apical del lóbulo superior derecho, que mide 25 mm de diámetro mayor. Nódulos centrolobulillares y árbol en brote en el lóbulo superior izquierdo Árbol traqueo-bronquial principal permeable. Tubo orotraqueal a 34 mm de la carina. Linfonodos mediastínicos de hasta 14 mm. Tronco de la arteria pulmonar aumentado de calibre hasta 36 mm. Placas calcificadas de ateroma aórticas y en tronco supraaórticos. Corazón aumentado de tamaño, con extensas calcificaciones de arterias coronarias. Signos de cirugía de revascularización miocárdica.

Impresión:
Condensación atelectásica de ambos lóbulos inferiores y língula. Opacidades en árbol en brote y nódulos centrolobulillares en el lóbulo superior izquierdo, que pueden estar en un contexto infeccioso. Moderado derrame pleural bilateral. Nodulo espiculado de aspecto sospechoso en el lobulo superior derecho.